Tomografía computada de tórax

Hallazgos:
Árbol traqueo-bronquial permeable. Ascenso del hemidiafragma derecho. Persiste alteración de la arquitectura pulmonar, caracterizada por opacidades reticulares intralobulillares subpleurales y vidrio esmerilado de predominio en los lóbulos inferiores y lóbulo medio, de predominio peribroncovascular, asociadas a bronquiolectasias y bronquiectasias por tracción, con disminución de volumen de los segmentos comprometidos, sin cambios significativos respecto a estudio previo. No se identifican imágenes de panalización. Tenue patrón de atenuación en mosaico pulmonar bilateral. Pequeños nódulos calcificados periféricos en la base derecha, benignos. No se observa nódulos sospechosos. Superficies pleurales y pericardio sin alteraciones. Corazón de tamaño normal. Grandes vasos del mediastino de trayecto y calibre conservado. Calcificaciones parietales aorticas, de arterias coronarias y troncos supraaórticos, sin cambios. El tronco arterial pulmonar mide 29 mm. Adenopatías en el mediastino, la mayor paratraqueal inferior derecha de 16 mm, sin variaciones significativas. Pequeños nódulos hipodensos tiroideos bilaterales. Hemangioma, espondilosis dorsal e incurvación escoliótica de la columna dorsal sin cambios.

Impresión:
Enfermedad pulmonar difusa con fibrosis, compatible con NSIP fibrosa, sin cambios significativos. Adenopatías mediastínicas, estables. Ateromatosis aorto-coronaria y de vasos supraaórticos.